Informe de TC de tórax
Hallazgos: Árbol tráqueo-bronquial principal permeable. Aorta torácica elongada, con calcificaciones parietales. Resto de grandes vasos mediastínicos de trayecto y calibre normal. Pulmones bien insuflados, sin sombras de condensación. Nódulo periférico, de 5 mm en el segmento basal lateral del lóbulo inferior derecho Derrame pleural derecho de moderada cuantía. No se observa linfonodos mediastínicos aumentados de tamaño. Corazón de tamaño normal. Calcificaciones de las arterias coronarias. Imagen ovalada, hipodensa, situada en el tercio medio del lóbulo derecho de la tiroides, de 1.2 cms de diámetro mayor. Neumoperitoneo en situación subdiafragmática anterior, en el contexto quirúrgico reciente.